Informe de TC de tórax

Hallazgos:
Árbol traqueobronquial permeable. No se observa imágenes de condensación. Nódulo sólido de 5 mm en el segmento apical del lóbulo superior derecho (imagen 107). Enfisema paraseptal y centrolobulillar de predominio en los ápices, con formación de algunas bulas de hasta 2 cm. Pleura y pericardio sin alteraciones. Grandes vasos de calibre y tamaño conservados. Algunas placas de ateroma parcialmente calcificadas en vasos supraaórticos y aorta. No se observa linfonodos mediastínicos aumentados de tamaño. Linfonodos hiliares derechos de hasta 7 mm, algunos con pequeñas calcificaciones. Corazón de tamaño normal. Calcificaciones en arterias coronarias. Espondilosis de columna dorsal leve. No se observa lesiones traumáticas ni iniltrativas del esqueleto torácico. Lóbulo tiroideo derecho aumentado de tamaño, con nódulos hipodensos en su interior, el mayor de estos de 25 mm, determina discreta disminución de calibre de la tráquea superior. Pequeña hernia hiatal por deslizamiento.

Impresión:
Enfisema pulmonar moderado. Nódulo pulmonar del lóbulo superior derecho de naturaleza indeterminada. Ateromatosis cálcica de vasos supraaórticos, coronarias y aorta. Bocio multinodular.